TC de tórax

Hallazgos:
Árbol traqueo-bronquial principal permeable. Disminución del derrame pleural bilateral, actualmente mínimo, asociado a leve disminución de las atelectasias parciales bibasales. No se identifican focos de condensación ni nódulos mayores de 6 mm. Corazón de tamaño conservado, con relación VD/VI < 1. Prótesis valvular aórtica, con disminución de la cantidad de líquido periprotésico y pericárdico, junto con reabsorción de las burbujas aéreas. Persisten escasas burbujas en la orejuela de la aurícula derecha. La colección hidroaérea con contenido hemático ubicada en el mediastino anterior, en estrecho contacto con el diafragma y pericardio, ha disminuido de tamaño respecto estudio previo, mide 33 x 30 x 150 mm en sus diámetros transverso, anteroposterior y cefalocaudal. Recanalización parcial del defecto de llene central de la rama de la arteria pulmonar para los segmentos apical derecho, posterior derecho y ápico-posterior izquierdo. Tronco la arteria pulmonar 28 mm de diámetro. Ateromatosis calcificada coronaria y aórtica Electrodos epipericárdicos. Alambres de esternotomía continuos, sin fracturas y bien alineados. Linfonodos mediastínicos de tamaño conservado Resto sin cambios significativos consignar.

Impresión:
Recanalización parcial del tromboembolismo pulmonar de las ramas segmentarias de ambos lóbulos superiores. Diminución de los cambios inflamatorios, del derrame pericárdico y de tamaño de la colección hidroaérea en el mediastino anterior, respecto estudio previo. Disminución del derrame pleural bilateral, actualmente mínimo, asociado a menor tamaño de las atelectasias parciales de ambos lóbulos inferiores.